Hallazgos: Vía aérea permeable. No se observa imágenes de condensación. Nódulos pulmonares bilaterales estables en número y tamaño. No han aparecido nuevos nódulos. Opacidades en vidrio esmerilado sin variaciones. Superficies pleurales y pericardio sin alteraciones. Corazón de tamaño normal. Grandes vasos mediastínicos de calibre y trayecto conservado. Estenosis del tronco venoso braquiocefalico izquierdo y de la vena yugular interna izquierda. No se observa linfonodos mediastínicos aumentados de tamaño. No se identifica lesiones óseas infiltrativas ni destructivas. Tiroides aumentada de tamaño con nódulos bilaterales hipodensos y heterogéneos de hasta 15 mm. Pequeñas calcificaciones mamarias izquierdas.
Impresión: Nódulos pulmonares estables en número y tamaño. Bocio nodular.